Tomografía computada de tórax

Hallazgos:
Tráquea y bronquios principales permeables. Pulmones adecuadamente insuflados, sin imágenes de condensación ni nódulos mayores de 5 mm. Opacidad en vidrio esmerilado en el segmento basal posterior del lóbulo inferior izquierdo, de aproximadamente 18 mm, no bien delimitable en estudio previo. Superficies pleurales y pericardio sin alteraciones. Corazón de tamaño normal. Grandes vasos mediastínicos de trayecto y calibre conservado. No se aprecian linfonodos mediastínicos aumentado de tamaño. Esqueleto torácico sin lesiones traumáticas ni expectoración. Pequeña hernia hiatal por deslizamiento.

Impresión:
Opacidad en vidrio esmerilado en el lóbulo inferior izquierdo, de naturaleza indeterminada, pudiera ser de origen inflamatorio. Se sugiere controlar.